Tomografía computada de tórax
Descripción de hallazgos: Tubo de traqueostomía bien posicionado. Enfisema pulmonar de predominio en los lóbulos superiores. No se observan focos de condensación solo algunas opacidades de aspecto atelectásico basal posterior bilateral. Derrame pleural laminar izquierdo. Corazón levemente aumentada de tamaño. Pericardio sin alteraciones. Linfonodos hiliares y mediastínicos de tamaño normal. Vías venosas con extremo insinuado en aurícula derecha.
Impresión: Examen sin hallazgos sugerentes de neumonia.